TC de tórax

Hallazgos:
Vía aérea principal permeable. Pulmones adecuadamente insuflados, sin imágenes de condensación. Nódulo pulmonar sólido de forma irregular de 13 mm en el lóbulo medio, que contacta la cisura mayor. Opacidades nodulares en vidrio esmerilado las de mayor tamaño de hasta 7 mm en lóbulo inferior derecho (imagen 151 y 135), de 5 mm y de 4 mm en lóbulo inferior izquierdo (imagen 112 y 195). Cicatriz en banda con calcificaciones en vértice derecho de aspecto secuelar. Trazas de enfisema centrolobulillar. Superficies pleurales y pericardio sin alteraciones. Grandes vasos mediastínicos son de calibre conservado. Ateromatosis aórtica. Corazón de tamaño conservado. Algunos linfonodos mediastínicos e hiliares calcificados. No se observan lesiones óseas destructivas en el esqueleto torácico.

Impresión diagnóstica:
Nódulo irregular de 13 mm en el lóbulo medio, se sugiere controlar con tomografía en 6 a 8 semanas y de persistir considerar sospechoso de lesión neoplásica. Múltiples nódulos en vidrio esmerilado bilaterales, de naturaleza indeterminada. Ateromatosis aórtica.